TC de tórax
Descripción de hallazgos: Examen técnicamente adecuado, con buena opacificación de la arteria pulmonar y sus ramas. Se observan múltiples defectos de llene en el árbol arterial pulmonar compatibles con trombos, a nivel de ambas ramas principales, segmentarias y subsegmentarias en forma bilateral. Tronco de la arteria pulmonar de 32 mm de diámetro. Cámara cardiaca derecha de tamaño aumentado, con relación VD/VI mayor a 1. Aorta ascendente mide 43 mm. No se observan linfonodos mediastínicos aumentados de tamaño. Superficies pleurales y pericardio sin alteraciones. Árbol traqueo-bronquial principal permeable, con tubo traqueal a 2,8 cm de la carina. Pulmones adecuadamente insuflados. Pequeños focos de condensación en vidrio esmerilado en lóbulo inferior derecho. Imágenes nodulares irregulares en lóbulo inferior derecho Esqueleto torácico sin lesiones.
Impresión: Tromboembolismo pulmonar masivo. Signos de sobrecarga ventricular derecha. Pequeñas condensaciones y nódulos en lóbulo inferior derecho.